Tomografía computada de tórax

Hallazgos:
Árbol traqueobronquial principal permeable. Leve enfisema pulmonar. En el lóbulo superior derecho se observan algunas opacidades en vidrio esmerilado distribución peribronquial que no estaban presentes en estudio de julio de 2018. No se identifican focos de condensación ni nódulos mayores de 4 mm. Bronquio atado con impactación mucosa en la língula. Quiste del espacio aéreo periférico a este mismo nivel. Leve engrosamiento pleural basal posterior izquierdo, sin cambios. Pericardio sin alteraciones. Corazón con prominencia del VD. Grandes vasos mediastínicos de calibre y trayecto conservados. Ateromatosis aórtica. Estenosis de la arteria subclavia izquierda en su origen mayor de 70% dado por una placa ateroma no calcificada. Drenaje venoso anómalo del lóbulo superior derecho en la vena cava. No se identifican linfonodos mediastínicos mayores de 10 mm. Cambios degenerativos en columna dorsal. Pequeña hernia hiatal.

Impresión diagnóstica:
Examen sin evidencias de diseminación secundaria. Opacidades en vidrio esmerilado del lóbulo superior derecho con mayor probabilidad inflamatorias. Leve enfisema pulmonar. Estenosis de la arteria subclavia izquierda y de drenaje venoso anómalo del lóbulo superior derecho, como hallazgo incidental.